Tomografía computada de tórax

Hallazgos:
La raíz aórtica de diámetro aproximado de 42 mm la región sinusal, en la aorta ascendente mide 36 mm, el arco aórtico transverso mide 30 mm y la aorta descendente 26 mm, en la aorta torácica marcadamente tortuosa, angulada en su segmento descendente. Existe ateromatosis caracterizada por placa parcialmente calcificada especialmente en tercio distal de la aorta descendente, con placas de superficie irregular. No observo disección, hematoma mural ni úlcera penetrante. Los troncos supraaórticos presentan secuencia de origen convencional, son marcadamente tortuosos, con placas calcificadas, sin estenosis significativas. Corazón aumentado de tamaño, cardiomegalia global, cicatriz de infarto antero septal y apical del VI, calcificación severa del anillo valvular mitral y moderada de la válvula aórtica. Calcificación coronaria severa. Arteria pulmonar y ramas principales permeables. Moderado derrame pleural bilateral. No observo adenopatías mediastínicas. Sonda enteral por esófago torácico con extremo distal a nivel gástrico. Vía venosa de trayecto intramuscular pectoral que ingresa a la vena subclavia izquierda, con su extremo distal extravascular en la región supraclavicular izquierda, hematoma intramuscular pectoral en torno al trayecto, no se reconoce elementos de sangrado activo. Vía venosa de inserción periférica de la extremidad superior derecha, con extremo distal en vena cava superior. Ambas venas subclavias, yugulares internas, troncos venosos y la vena cava superior se observan permeables al igual que la vena cava inferior. En la imagen del abdomen superior se aprecia un nódulo renal izquierdo de aspecto neoplásico. Vía aérea central permeable, pulmones escasamente insuflado, presentando múltiples opacidades parcheadas de relleno alveolar de distribución peribronquial bilaterales.

Impresión diagnóstica:
Vía venosa la región infraclavicular izquierda, con trayecto intramuscular y hematoma pectoral izquierdo asociado, su extremo distal se encuentra en posición extravascular. Moderado derrame pleural bilateral. Múltiples focos de relleno alveolar, plantea edema versus neumonía multifocal. Derrame pleural bilateral. Enfermedad coronaria, secuela de infarto antero septal apical. Calcificación severa del anillo mitral. Esclerosis cálcica de la válvula aórtica. Ateromatosis aórtica, marcada tortuosidad de los troncos supraaórticos.